TOMOGRAFÍA COMPUTADA DE TÓRAX
HALLAZGOS: Árbol traqueo-bronquial principal permeable. Hidro-neumotórax izquierdo asociado a realce de la pleura en la base pulmonar, con aspecto de empiema, de mayor cuantía que en examen previo, con tubo pleural ingresando por quinto espacio intercostal con su extremo en tercio superior del hemitórax. Leve derrame pleural derecho, no visualizado en examen previo. Condensación atelectásica de segmentos basales del LII, similar a examen previo. Existe también atelectasia subsegmentaria de segmentos basales derechos. Pequeño foco de condensación en el segmento apical del LSD, no visualizado en examen previo. Grandes vasos mediastínicos de trayecto y calibre conservados. Catéter venoso central subclavio izquierdo con su extremo en vena cava superior. Corazón levemente aumentado de tamaño. Pericardio sin alteraciones. Adenopatías paraaórticas y de la ventana aorto-pulmonar de hasta 16 mm, no visualizadas en examen previo. Prótesis metálica con extremo proximal en tercio inferior del esófago y extremo distal en antro gástrico. Sonda enteral avanzada hasta el abdomen. Esqueleto torácico sin lesiones.
IMPRESIÓN: Hidro-neumotórax izquierdo con aspecto de empiema, de mayor cuantía que en examen previo. Leve derrame pleural derecho. Condensación atelectásica de segmentos basales del LII, similar a examen previo. Pequeño foco de condensación en el segmento apical del LSD, no visualizado en examen previo.